TC DE TÓRAX

HALLAZGOS:
Árbol traqueo-bronquial principal permeable. Atelectasias bibasales subsegmentarias. Se han resuelto la mayoría de las áreas de condensación, vidrio esmerilado y árbol en brote descritos previamente. Persisten tres pequeños focos de condensación en la base derecha, que actualmente se encuentran de menor tamaño. No se observan nuevos focos de condensación. Leve enfisema centrolobulillar. Foco seudonodular en el segmento anteromedial del lóbulo inferior izquierdo. Nódulos pulmonares de segmento apical LSD de 5 mm (imagen 34), y del segmento apico-posterior del LSI sin cambios (imagen 38) Derrame pleural bilateral de escasa cuantía. Pericardio sin alteraciones. Corazón aumentado de tamaño. Severa ateromatosis coronaria calcifida. Aorta ascendente con prótesis. Marcada ateromatosis calcificada de la aorta torácica y abdominal. Múltiples adenopatías de hasta 13 mm de diámetro menor cervicales inferiores. Adenopatías paratraqueales superiores derechas, paratraqueales inferiores izquierdas y subcarinales de hasta 11 mm de diámetro menor, sin cambios significativos. Esqueleto torácico sin lesiones traumáticas ni infiltrativas evidentes. Gastroostomía en pared abdominal anterior sin colecciones en su trayecto. Esqueleto torácico con cambios degenerativos, sin cambios. Lipoma intramuscular de 35 mm en región infraescapular izquierda y colelitiasis, conocidos.

IMPRESIÓN DIAGNÓSTICA:
Resolución de la mayoría de la opacidades parenquimatosas pulmonares con respecto a estudio previo. Persiste algunas opacidades basales, una de contorno pseudonodular en la base izquierda sería recomendable controlar. Leve derrame bilateral, similar a estudio previo. Nódulos pulmonares sin cambios. Cardiomegalia y severa ateromatosis coronaria y aortica calcificada. Adenopatías mediastínicas y cervicales sin cambios significativos. Gastrostomía sin alteraciones evidentes.